Informe de TC de tórax

Hallazgos:
Árbol traqueobronquial principal permeable. No se observan focos de condensación. Numerosos nódulos pulmonares sólidos bilaterales, de distribución aleatoria, algunos irregulares, con de mayor tamaño en parénquima expandido de 13 mm en el segmento basal anteromedial del lóbulo inferior izquierdo. Atelectasia completa del lóbulo medio y de los segmentos basales del lóbulo inferior derecho, los cuales también muestran numerosas lesiones nodulares hipodensas. Trazas de enfisema centroacinar. Moderado a severo derrame pleural derecho, con densidad líquida homogénea. Pleura engrosada hacia el aspecto posterior y basal del campo pulmonar derecho, con algunas áreas nodulares de hasta 6 mm de espesor, más evidente en imágenes tardías del estudio abdominal. Corazón de tamaño normal. Defecto de llene central de la rama arterial para los segmentos ápico-posterior del lóbulo superior izquierdo y basal posterior del lóbulo inferior izquierdo. También se aprecia un dudoso defecto en una rama segmentaria de la língula. Tronco de la arteria pulmonar de calibre normal, mide 28 mm a nivel de la bifurcación. Aorta torácica de calibre normal. Leve ateromatosis aórtica y de vasos supraaórticos. No identifico linfonodos mediastínicos aumentados de tamaño. No se observan lesiones agresivas evidentes en el esqueleto torácico. Calcificaciones periarticulares glenohumerales derechas, que pueden estudiarse dirigidamente.

Impresión:
Tromboembolismo pulmonar agudo en ramas segmentarias del campo pulmonar derecho de aspecto agudo y sin signos de sobrecarga ventricular derecha. Nódulos pulmonares bilaterales de aspecto metastásico. Engrosamiento pleural nodular derecho, posiblemente por compromiso secundario. Moderado a severo derrame pleural derecho, con atelectasia completa del lóbulo medio y de los segmentos basales del lóbulo inferior derecho. Leve enfisema pulmonar. Leve ateromatosis aórtica y de vasos supraaórticos.